Hallazgos: Prótesis de aorta ascendente con dos anillos situados en la unión sinotubular y en la aorta ascendente, leve acodadura del segmento protésico, con lumen permeable sin áreas de estenosis significativa, con diámetro mínimo luminal de 27 x 28 mm. Flap de disección que se extiende desde la aorta ascendente distal al menos hasta las arterias ilíacas externas. El falso lumen está permeable, presenta un trombo localizado en el arco - istmo, inmediatamente posterior al origen de la subclavia izquierda. Varios puntos de reentrada de la disección en la aorta torácica descendente proximal, en la aorta abdominal a nivel del tronco celíaco y la altura de la emergencia de las arterias renales. El tronco celíaco, la arteria mesentérica inferior y la arteria renal izquierda se originan del lumen falso. El flap de disección compromete el lumen de la arteria mesentérica superior. Troncos supraaórticos y la arteria renal derecha se originan del lumen verdadero. Leve compresión del lumen verdadero por el lumen falso en el tercio medio de la aorta torácica descendente. Segundo flap de disección corto en el lumen verdadero en la aorta descendente supradiafragmática. Medidas de la raíz aórtica y aorta: Anillo aórtico: 23 x 27 mm, porción sinusal 35 x 40 x 44 mm, unión sinotubular 30 x 39 mm, aorta ascendente proximal 39 x 43 mm, aorta ascendente distal 38 x 39 mm, arco aórtico 35 x 39 mm, istmo - aorta descendente proximal (máximo) 37 x 44 mm, aorta supradiafragmática 32 x 35 mm. Adecuada emergencia de las arterias coronarias, con algunas placas calcificadas. El tronco de la arteria pulmonar mide 26 mm. Corazón de tamaño normal, sin derrame pericárdico. No se observa derrame pleural. Adenopatía paratraqueal inferior derecha de 12 mm. Escasa cantidad de contenido hipodenso residual postquirúrgico en el mediastino adyacente a la zona quirúrgica. Árbol traqueobronquial principal permeable. Secreciones traqueales. No se observa focos de condensación. Tenue vidrio esmerilado en las regiones anteriores basales de los lóbulos inferiores, inespecífico. No se observa nódulos pulmonares mayores 5 mm. Esqueleto óseo torácico sin lesiones de aspecto agresivo. Alambres de esternotomía continuos.
Impresión: Cambios post quirúrgicos de disección aórtica tipo A, con prótesis de aorta ascendente con acodadura, sin estenosis. Disección de la aorta toracoabdominal con extensión a arterias iliacas externas, según lo descrito. Leve dilatación de la raíz aórtica, aorta ascendente, arco aórtico y aorta torácica descendente, con diámetro máximo de 44 mm en la aorta ascendente proximal. Adenopatía paratraqueal derecha. Ateromatosis coronaria.